TC de tórax
Hallazgos: Árbol traqueo bronquial principal permeable. Pulmones sin imágenes de condensación ni nódulos de aspecto sospechoso. Nódulos cisurales izquierdos de morfología poligonal con aspecto de linfonodos, sin cambios respecto a estudio previo. Superficies pleurales y pericardio sin alteraciones. Corazón de tamaño normal. Grandes vasos mediastínicos de trayecto y calibre conservado. Linfonodos mediastínicos de tamaño normal. No se observan lesiones óseas de aspecto infiltrativo en esqueleto torácico.
Impresión: Examen sin hallazgos patológicos.